Tomografía computada de tórax

Descripción de hallazgos:
Arteria pulmonar a nivel de tronco ramas prinicpales y segmentarias se encuentra permeable y de calibre normal. Árbol tráqueo-bronquial principal permeable. Pulmones bien insuflados, sin sombras de condensación ni nódulos. No se observa derrame pleural. No se observa linfonodos mediastínicos aumentados de tamaño. Corazón de tamaño normal.

Impresión:
Examen negativo para TVP